Hallazgos:
Vía aérea principal permeable. No se observa focos de condensación. Atelectasia bibasales. Persisten dos pequeños nódulos pulmonares sin cambios significativos (imágenes 96 y 65). No han aparecido nuevos nódulos. Persiste opacidad focal en vidrio esmerilado en el segmento apical de lóbulo superior izquierdo de aspecto residual, sin cambios (imagen 37). No se observa derrame pleural. Grandes vasos mediastínicos permeables y de calibre normal. Corazón de tamaño normal. Linfonodos mediastínicos sin cambios. Reservorio subcutáneo pectoral izquierdo con catéter con extremo distal insinuado vena cava superior. Esqueleto torácico sin lesiones destructivas.

Impresión diagnóstica:
Pequeños nódulos pulmonares bilaterales y opacidad focal en el lóbulo superior izquierdo sin variaciones.